Tomografía computada de tórax
Descripción de hallazgos: Foco de consolidación en el segmento anterior y posterior del lóbulo superior derecho. Engrosamiento bronquial difuso. Superficies pleurales normales. Grandes vasos de configuración y calibre conservado. La aorta ascendente mide 28 mm y la descendente 22 mm. El tronco de la arteria pulmonar principal mide 25 mm. Corazón de tamaño normal. Múltiples linfonodos mediastínicos menores de 10 mm.
Impresión: Neumonia del lóbulo superior derecho. Adenopatías mediastínicas.